Tomografía computada de tórax
Antecedentes: Resección del tumor de uraco,. Control post quirúrgico.
Hallazgos: Vía aérea central principal permeable. No identifico focos de condensación. Pequeños nódulos pulmonares de entre 3 y 4 mm en segmentos apical del lóbulo superior derecho (imagen 57), medial del lóbulo medio (imágenes 138 y 148) y basal anterior del lóbulo inferior derecho (imagen 195), corazón de tamaño normal. Grandes vasos mediastínicos de calibre y trayecto conservados. Reservorio de quimioterapia región pectoral derecha, con extremo distal del catéter en vena cava superior. No se observa derrame pleural ni pericárdico. No identifico adenopatías mediastínicas ni axilares. Esqueleto torácico sin lesiones agresivas. Pequeño nódulo denso de 7 mm en tejido mamario izquierdo.
Impresión: Pequeños nódulos pulmonares derechos, indeterminados.